Informe de TC de tórax

Hallazgos:
Árbol tráqueo-bronquial principal permeable. Grandes vasos mediastínicos de trayecto y calibre normal. Neumotórax derecho de aproximadamente un 20%. Bulas subpleurales y apicales de aproximadamente 23 mm, dos en el vértice pulmonar derecho y una en el izquierdo. Tubo pleural bien posicionado. Área de aumento de la atenuación con broncograma aéreo en el lóbulo inferior derecho de aspecto atelectásico. Tenue opacidad en vidrio esmerilado en lóbulo medio. No se observa derrame pleural. No se observa linfonodos mediastínicos aumentados de tamaño. Corazón de tamaño normal.

Impresión diagnóstica:
Neumotórax derecho de aproximadamente un 20%. Bulas subpleurales en ambos vértices pulmonares. Tubo pleural bien posicionado. Área de aumento de atenuación en lóbulos inferiores.